Informe de TC de tórax
Descripción de hallazgos: Traquea y bronquios permeables, de calibre conservado. Pulmones hipoinsuflados. No se observan focos de condensación ni nódulos pulmonares. Superficies pleurales normales. Grandes vasos de trayecto y calibre normal. Placa de ateroma calcificada en la pared aórtica. Corazón prominente en el ventrículo izquierdo. Linfonodos mediastínicos, hiliares y parietales normales.
Impresión: Ateromatosis aórtica.